TC DE TÓRAX

DESCRIPCIÓN DE HALLAZGOS:
Examen técnicamente adecuado, con buena opacificación de la arteria pulmonar y sus ramas. No se observan defectos de llene en el árbol arterial pulmonar compatibles con trombos. Tronco de la arteria pulmonar de 28 mm de diámetro. Cámaras cardiacas de tamaño conservado, con relación VD/VI < 1. Grandes vasos mediastínicos sin alteraciones. Como variante atómica se aprecia origen común de la carótida común izquierda y del tronco braquiocefálico. No se observan linfonodos mediastínicos aumentados de tamaño. Superficies pleurales y pericardio sin alteraciones. Árbol traquebronquial principal permeable. Imágenes de árbol en brote en el LM, de predominio en el segmento lateral. Algunos nódulos en vidrio esmerilado en ambos ápices pulmonares, el de mayor tamaño mide 7 mm en el segmento apical del LSI. Esqueleto torácico sin lesiones.

IMPRESIÓN:
Estudio sin hallazgos sugerentes de tromboembolismo pulmonar. Árbol en brote y nódulos en vidrio esmerilado que sugieren compromiso de origen infeccioso.